Tomografía computada de tórax

Hallazgos:
Tubo traqueal a 3.5 cm de la carina. Ha disminuido levemente el derrame pleural bilateral, al comparar con estudio anterior, así como también la condensación en los lóbulos inferiores. Opacidad en vidrio esmerilado de distribución central, peribronquial inespecífica, que puede estar dado por edema. Corazón y grandes vasos sin cambios. Linfonodos mediastínicos de tamaño normal. Vía venosa con extremo en vena cava superior.